Hallazgos: Artefacto por movimiento respiratorio, que degrada la calidad del estudio. Adecuado contraste de la arteria pulmonar y sus ramas principales. No se observa defectos de llene sugerentes de trombos. Tronco arteria pulmonar de calibre normal. Corazón aumentado de tamaño, a expensas de las cámaras izquierdas. No se observa derrame pericárdico. Calcificaciones en arterias coronarias. Aorta torácica de calibre conservado, con placas de ateroma parcialmente calcificadas parietales, así como en los troncos supraaórticos, los que se encuentran elongados. Linfonodos mediastínicos de tamaño normal. No se observa derrame pleural. Glándula tiroides pequeña, heterogénea. Vía aérea principal permeable. No se observa focos de condensación. Atelectasias bibasales. No se observa nódulos pulmonares de aspecto sospechoso. Enfisema centrolobulillar bilateral moderado Esqueleto torácico sin lesiones infiltrativas. Quistes renales bilaterales de aspecto simple.
Impresión: Sin evidencias de tromboembolismo pulmonar. Ateromatosis aortocoronaria. Cardiomegalia. Atelectasias bibasales. Enfisema pulmonar. Quistes renales.